INFORME DE TC DE TÓRAX
DESCRIPCIÓN DE HALLAZGOS: Árbol traqueo-bronquial principal permeable. Pulmones adecuadamente insuflados, sin imágenes de condensación. Nódulo de 5 mm de diámetro en el segmento anterior del lóbulo superior derecho (imagen 188). Escasas atelectasias subsegmentarias en língula y lóbulo medio. Superficies pleurales y pericardio sin alteraciones. Corazón de tamaño normal. Grandes vasos mediastínicos de trayecto y calibre normales. No se observan linfonodos mediastínicos aumentados de tamaño. Linfonodos calcificados hiliares y paratraqueales derechos. Esqueleto torácico sin lesiones. Densidad hepática difusamente disminuida, compatible con esteatosis.
IMPRESIÓN: Pequeño nódulo pulmonar en el segmento anterior del lóbulo superior derecho, de naturaleza indeterminada. Esteatosis hepática.